TC de tórax
Hallazgos: Árbol traqueo bronquial principal permeable. Elevación de hemidiafragma izquierdo, en aproximadamente 50% de la longitud cráneo- caudal del hemitórax, aunque significativamente menor que en examen previo. Cambios de aspecto postquirúrgico en la cúpula frénica izquierda posterior, las porciones evaluables del diafragma son muy delgadas, aparentemente hay un material protésico, sin demostrarse discontinuidades categóricas significativas. Atelectasias parciales de los segmentos apicoposterior del lóbulo superior y basales del lóbulo inferior de pulmón izquierdo. Material quirúrgico en la zona de la língula. El lóbulo inferior izquierdo ha reexpandido significativamente. No se observan imágenes de condensación ni nódulos de aspecto sospechoso. No se evidencia derrame pleural. Pericardio fino. Corazón de tamaño normal Grandes vasos mediastínicos son de trayecto normal. Linfonodos hiliares y mediastínicos son de tamaño normal. Esqueleto torácico sin lesiones infiltrativas. Calcificaciones benignas medidas izquierdas. Secuela de fractura del séptimo arco costal lateral izquierdo. Lesión de aspecto quístico y cálculos calcificados de hasta 4 mm en riñón izquierdo, sin hidronefrosis.